Tomografía computada de tórax

Descripción de hallazgos:
Vía aérea principal permeable. No se observa imágenes de condensación. Persiste numerosos nódulos pulmonares bilaterales en vidrio esmerilado que no han variado en tamaño ni en número respecto a examen previo. No se observa derrame pleural ni neumotórax. Grandes vasos mediastínicos de trayecto y calibre normales. Corazón de tamñao normal. Linfonodos cervicales, mediastínicos y axilares bilaterales sin cambios . Tiroides difusamente aumentada de tamaño, con algunas imágenes nodulares hipodensas bilaterales. Nódulos sólidos mamarios bilaterales, sin cambios significativos de tamaño. Colelitiasis.

Impresión:
Nódulos pulmonares bilaterales en vidrio esmerilado estables en número y tamñao. Nódulos mamarios bilaterales sin cambios. Bocio multinodular.